Informe de TC de tórax
Descripción de hallazgos: Adecuado contraste de arteria pulmonar y ramas principales. No se observa defectos de llene sugerentes de trombos agudos o crónicos. El tronco de la arteria pulmonar mide 33 mm. Corazón de tamaño conservado, con una relación VD-VI menor a 1. Calcificaciones en arterias coronarias. Aorta ascendente aumentada de calibre en el segmento tubular, mide aproximadamente 47 mm. Algunas placas de ateroma parcialmente calcificadas parietales aórticas. Linfonodos mediastínicos de tamaño normal. Vía aérea principal permeable. No se observa imágenes de condensación. Tenues opacidades en vidrio esmerilado pulmonares bilaterales de distribución en parche, dando un patrón en mosaico. Nódulo pulmonar sólido de 7 mm en el segmento superior del lóbulo inferior izquierdo y opacidad nodular periférica de 7 mm en el segmento ápico-posterior del lóbulo. No se observa derrame pleural ni neumotórax.
Impresión: Examen sin evidencias de tromboembolismo pulmonar. Aumento de calibre de la arteria pulmonar, hallazgo, que asociado al tenue patrón en mosaico bilateral son compatibles con hipertensión pulmonar. Dilatación de aorta ascendente. Ateromatosis cálcica de aorta y de arterias coronarias. Nódulos pulmonares izquierdos de naturaleza indeterminada, se sugiere controlar con TAC de tórax en 6 meses.